TOMOGRAFÍA COMPUTADA DE TÓRAX

HALLAZGOS:
Examen técnicamente adecuado, con buena opacificación de la arteria pulmonar y sus ramas. No se observan defectos de llene en el árbol arterial pulmonar compatibles con trombos. Tronco de la arteria pulmonar aumentado tamaño, mide 34 mm de diámetro. El resto de los vasos mediastínicos sin alteraciones. Cámaras cardiacas de tamaño conservado, con relación VD/VI < 1. No se observan linfonodos mediastínicos aumentados de tamaño. Moderado derrame pleural bilateral hacia el aspecto más declive, de mayor cuantía con respecto al estudio previo. No se observa derrame pericárdico. Árbol traqueo-bronquial principal permeable. Tubo endotraqueal con extremo distal a 48 mm de la carina. Opacidades centrolobulillares que comprometen el lóbulo medio y el segmento posterior del lóbulo superior derecho, que impresiona de mayor cuantía. Atelectasias lobares parciales en ambas bases, con foco de condensación que compromete el segmento superior, basal medial y basal anterior del lóbulo inferior derecho. Bandas cicatriciales en el ápex izquierdo. No se observan nódulos de carácter sospechoso. Esqueleto torácico sin lesiones traumáticas ni infiltrativas evidentes. Catéter venoso yugular derecho, con extremo distal en la vena cava superior. Sonda enteral con extremo distal bajo el diafragma.

IMPRESIÓN:
Examen sin evidencias de tromboembolismo pulmonar. Moderado derrame pleural bilateral, de mayor cuantía. Foco de condensación en el lóbulo inferior derecho. Leve aumento de los focos de bronquiolitis en comparación con control previo. Signos de hipertensión pulmonar.